Hallazgos:
Árbol traqueo-bronquial principal permeable. Pulmones adecuadamente insuflados, sin imágenes de condensación ni nódulos. Superficies pleurales y pericardio sin alteraciones. Corazón de tamaño normal. Grandes vasos mediastínicos de trayecto y calibre normales. No se observan linfonodos mediastínicos aumentados de tamaño. Porciones evaluables del esófago se observan colapsadas, sin evidencias de cuerpos extraños intraluminales.

Impresión diagnóstica:
Examen sin hallazgos patológicos.